TC de tórax
Hallazgos: Vía aérea central permeable. Persiste el engrosamiento parietal bronquial, bronquiectasias y tapones mucosos de los bronquios subsegmentarios del LII y LSD, asociado a engrosamiento fibroso parenquimatoso y atelectasias segmentarias secundarias, sin cambios. También persiste de similar cuantía los nódulos centrolobulillares del LII, el pequeño foco de vidrio esmerilado del segmento posterior del LSD y las pequeñas imágenes quísticas del segmento superior del LII y segmento posterior del LSD. No ha aparecido derrame pleural ni neumotórax. Corazón de tamaño normal, sin derrame pericárdico. Tronco de la arteria pulmonar mide 30 mm, sin cambios. Restos de los grandes vasos mediastínicos de calibre conservados. Similar tamaño y número de las adenopatías mediastínicas y cervicales, la de mayor tamaño subcarinal de 12 mm. No han aparecido lesiones óseas destructivas en el esqueleto torácico. Se ha retirado el catéter venoso subclavio izquierdo. Resto sin cambios.
Impresión diagnóstica: Adenopatías cervicales y mediastínicas sin variaciones significativas respecto a estudio previo. Nódulos centrolobulillares del LII y pequeño foco de vidrio esmerilado del segmento posterior del LSD sin cambios.